Informe de TC de tórax

Descripción de hallazgos:
Corazón y vasos del mediastino de calibre y trayecto normal. No observo adenopatías mediastínicas. Venosa subclavia izquierda con extremo distal en vena cava superior. Tráquea, bronquios principales permeables, pulmones adecuadamente insuflados, sin imágenes de consolidación o nódulos. Bandas atelectásicas en ambas bases pulmonares. No observo neumotórax, derrame pleural laminar izquierdo. En la estructura ósea del tórax no observo lesiones destructivas.

Impresión:
Sin evidencias de diseminación de primario conocido.